Tomografía computada de tórax
Descripción de hallazgos: Tráquea y bronquios principales permeables. Múltiples nódulos sólidos de distribución aleatoria en todos los lóbulos pulmonares, que han aumentado levemente de tamaño. Por ejemplo, nódulo sólido en segmento medial del lóbulo medio de 5 mm, ahora mide 6 mm (Imagen 193) y otro en el lóbulo inferior izquierdo aumento de 5 a 7 mm (imagen 222) No se identifican focos de condensación ni derrame pleural. Pericardio sin alteraciones. Corazón de tamaño normal. Grandes vasos mediastínicos de calibre conservado. Ateromatosis aórtica parcialmente calcificada. Linfonodos hiliares y mediastínicos de tamaño normal. No se identifican lesiones óseas traumáticas ni destructivas. Cambios degenerativos cervicales y dorsales.
Impresión: Leve aumento del tamaño de los implantes secundarios pulmonares. Ateromatosis aórtica.